TC DE TÓRAX
HALLAZGOS: Árbol tráqueo-bronquial principal permeable. Sin imágenes de condensación pulmonar. Nódulos sólidos de 4 mm en el segmento basal lateral del lóbulo inferior izquierdo y del segmento posterior del LSD sin cambios (imágenes 226 y 67). No han aparecido nuevos nódulos. Superficies pleurales y pericárdica sin alteraciones. Corazón de tamaño normal. Grandes vasos mediastínicos de trayecto y calibre normales. No se observa linfonodos mediastínicos aumentados de tamaño. Esqueleto torácico sin lesiones traumáticas o destructivas evidentes.
IMPRESIÓN: Pequeño nódulo pulmonar del lóbulo inferior izquierdo, de naturaleza indeterminada, sin variaciones.